Hallazgos:
Aorta torácica permeable, de trayecto elongado, con placas de ateroma parcialmente calcificadas que no determinan estenosis significativa. Dilatación de la aorta ascendente, mide hasta 43 mm de diámetro. Arco aórtico distal mide 31 mm de diámetro. Aorta torácica descendente mide 29 mm de diámetro. No se observan flap de disección, hematomas, pseudoaneurismas ni áreas estenosis significativa. Troncos supraaórticos muy elongados, permeables y de calibre normal. Tronco de la arteria pulmonar de calibre en límite máximo normal, mide 30 mm de diámetro. No se identifican trombos en sus ramas principales. Leve dilatación del VD. Pequeña área hipodensa miocárdica septo apical asociado a adelgazamiento del VI. Calcificaciones coronarias y del plano valvular aórtico. Leve derrame pericárdico. No se observan linfonodos mediastínicos, hiliares ni axilares aumentado de tamaño. Nódulo tiroideo derecho y hipodenso de 16 mm con pequeña calcificación periférica. No se identifica derrame pleural ni neumotórax. Árbol traqueo-bronquial principal permeable. Pulmones adecuadamente insuflados, sin imágenes de condensación ni nódulos sospechosos. Pequeño nódulo sólido de 3 mm en el segmento superior del lóbulo inferior izquierdo (imagen 129). Bandas atelectásicas subsegmentarias basales derechas y lingulares. Esqueleto torácico sin lesiones de aspecto agresivo. secuela de fractura del primer arco costal izquierdo. Disminución de la densidad hepática. Pequeño shunt porto-suprahepático en el segmento IVA. Engrosamiento parietal focal del fondo vesicular. Quistes renales bilaterales de hasta 16 mm.

Impresión:
Dilatación de la aorta ascendente. Dilatación del VD. Imagen sugerente de infarto antiguo septo-apical del VI. Leve derrame pericárdico. Degeneración esclerótica valvular aórtica. Ateromatosis aortocoronaria. Nódulo tiroideo derecho. Esteatosis hepática. Engrosamiento parietal del fondo vesicular que puede estar en contexto de adenomiomatosis, se sugiere estudio dirigido. Quistes renales bilaterales.